Tomografía computada de tórax
Descripción de hallazgos: Árbol tráqueo-bronquial principal permeable. Pulmones bien insuflados, sin imágenes de condensación ni nódulos sospechosos. Quiste de 10 mm en el segmento posterior del lóbulo inferior izquierdo. Grandes vasos mediastínicos de trayecto y calibre normal. Placas de ateroma calcificado en aorco aórtico y vasos supra aórticos. No se observa derrame pleural ni pericárdico. No se observa linfonodos mediastínicos aumentados de tamaño. Corazón de tamaño normal. Esqueleto óseo sin evidencia de lesiones destructivas o infiltrativas.
Impresión: Ateromatosis aórtica y supra-aórtica.